Tomografía computada de tórax

Descripción de hallazgos:
Artefacto de movimiento respiratorio, lo que limita el estudio. Hipoinsuflación. Vía aérea principal permeable. En el parénquima pulmonar se evidencia aparición de focos de condensación y opacidades en vidrio esmerilado en los lóbulos superiores, medio e inferior izquierdo, de predominio basal y distribución predominantemente periférica. Atelectasia pasiva casi total del lóbulo inferior derecho. Ha aumentado el derrame pleural derecho, actualmente moderado y con signos de loculación en el lóbulo medio; y ha disminuido a izquierda, evidenciándose laminar. Corazón aumentado de tamaño. Ateromatosis de vasos coronarios. No se observa derrame pericárdico. Grandes vasos mediastínicos permeables. Ateromatosis aórtica y de vasos supraaórticos. Leve dilatación del tronco de la arteria pulmonar, sin cambios significativos. Adenopatía paratraqueal inferior derecha de 10 mm. Esqueleto torácico sin lesiones traumáticas ni destructivas.

Impresión diagnóstica:
Neumonía multifocal. Dada su distribución y el contexto epidemiológico, se sugiere descartar infección por COVID-19. Derrame pleural bilateral, moderado a derecha y con signos de loculación, y laminar a izquierda. Atelectasia pasiva casi total del lóbulo inferior derecho. Adenopatía mediastínica, posiblemente reactiva. Resto del estudio sin otros hallazgos de relevancia que consignar.